Hallazgos: Extenso enfisema centrolobulillar. Fibrosis cortical en segmentos anteriores de ambos lóbulos superiores. Opacidades de ocupación del espacio aéreo en segmentos basales posteriores de ambos lóbulos inferiores (mayor a derecha), asociado a distorsión y dilatación de estructuras bronquiales y otras imágenes de contenido aéreo que pueden corresponder a panal o áreas de enfisema. En el segmento superior del LID la ocupación del espacio aéreo es mas confluente con ausencia de broncograma aéreo, adquiriendo una morfologia parcialmente nodular. Tráquea y bronquios principales permeables. Arteria subclavia derecha aberrante de curso retroesofágico, con dilatación en su origen (2 cm). Aorta de trayecto y calibre normal, con pequeñas placas calcificadas en el arco y aorta descendente. Corazón de tamaño normal. Calcificaciones en arterias coronarias. Disminución difusa de la densidad ósea. Deformidad en cuña de varias vertebras dorsales por aplastamiento de sus plataformas superiores.
Impresión: Extenso enfisema centrolobulillar asociado a fibrosis pulmonar. Por la distribución de la fibrosis se sugiere considerar la posibilidad de asociación con enfermedad del tejido conectivo. Focos de condensación en lóbulos inferiores, cuya naturaleza no es posible precisar. El diagnóstico diferencial incluye etiologia infecciosa y neoplásica. Ateromatosis aortica y coronaria.